Hallazgos:
Traquea y bronquios principales permeables. Disminución de volumen y leve condensación en el segmento lateral del lóbulo medio y lingular inferior. No se observan focos de condensación ni nódulos Bronquios segmentarios distales de calibre normal. Grandes vasos de configuración normal. Ateromatosis aórtica. Arteria pulmonar principal aumentada levemente de diámetro, mide 3,1 cm. No se observa linfonodos hiliares o mediastínicos aumentados de tamaño. Nódulo supra renal derecho con una densidad de 30 UH, sin uso de contraste endovenoso. Aereobilia. Pequeñas calcificaciones pancreáticas, con conservación del grosor y morfología de la glándula.

Impresión diagnóstica:
Atelectasia del los segmentos lateral del lóbulo medio y lingular inferior. Ateromatosis aórtica. Leve aumento del diámetro de la arteria pulmonar que podría estar en el contexto de una hipertensión pre o post capilar. Nódulo supra renal derecho de aspecto tomográfico indeterminado, con este examen sin uso de contraste endovenoso. Pequeñas calcificaciones pancreáticas. Aereobilia.